Hallazgos: Tráquea y bronquios principales permeables. Leve engrosamiento bronquial Donde antes se observan las opacidades nodulares centrolobulillares con morfología de árbol en brote, se ha agregado un pequeño foco de condensación en el segmento posterior del lóbulo inferior izquierdo. Diminución de los tenues nódulos centrolobulillares de ambos lóbulos superiores. No se observan nódulos pulmonares sospechosos. Grandes vasos mediastínicos de calibre conservado. Vía venosa yugular derecha con extremo distal en vena cava superior. Leve dilatación venosa proximal braquiocefálica derecha en relación al trayecto de la vía venosa. Mínimo cantidad de líquido pericárdico, de menor cuantía respecto estudio previo. No se observa derrame pleural significativo. No se observan adenopatías mediastínicas. Esqueleto torácico sin lesiones destructivas evidentes. Calcificaciones de hasta 2 mm en los grupos caliciales superiores de ambos riñones.
Impresión: Ha aparecido un pequeño foco condensación en segmento basal posterior de lóbulo inferior izquierdo, de aspecto inflamatorio infeccioso. Aparente dilatación de la vena braquiocefálica asociado a catéter en este estudio no contrastado, hallazgo que puede traducir trombosis. Nefrolitiasis bilateral. Resto del estudio sin cambios.